Informe de TC de tórax
ANTECEDENTES CLINICOS: Obs. Disección aórtica. Aorta ascendente dilatada. Se visualizan múltiples placas ateromatosas calcificadas, en el arco aórtico, aorta descendente, abdominal y arterias iliacas, estas últimas se observan algo tortuosas. No se observa flap de disección. Actualmente hay engrosamiento difuso de la pared aórtica. Las ramas del arco aórtico se observan permeables en su origen, con algunas placas ateromatosas, sin estenosis significativa. Tronco celiaco permeable en su origen, al igual que sus ramas. La arteria mesentérica superior se observa permeable, sin estenosis significativa, a distal las ramas mesentéricas se opacifican en forma adecuada, con asas intestinales son de calibre y grosor parietal normal. Las arterias renales presentan placas ateromatosas en el ostium, sin estenosis significativa. Se observa una arteria polar derecha. Corazón aumentado de tamaño en forma global. No se observa derrame pericárdico. La arteria pulmonar presenta un tronco de calibre dentro de límites normales. No se observan adenopatías. Parénquima pulmonar sin alteraciones. El árbol traqueobronquial se observa permeable. Hígado, bazo y páncreas de forma, tamaño y densidad tomográfica normal. Vesícula parcialmente distendida, de paredes finas. Vía biliar intra y extrahepática de calibre conservado. Estomago escasamente distendido de pared no evaluable. Divertículo duodenal localizado en la segunda porción del duodeno de hasta 2,3 cms de diámetro. Riñones bien situados, de grosor parenquimatoso levemente disminuido, con múltiples cicatrices renales bilaterales y pequeños quistes renales bilaterales, no se observan signos de hidroureteronefrosis ni litiasis. Ureteres finos. Vejiga escasamente distendida, de pared no evaluable. Próstata aumentada de tamaño. Asas de intestino delgado y marco cólico de calibre normal, múltiples divertículos en colon sigmoides sin signos de complicación. No se observa líquido libre intra abdominal ni adenopatías mayores de 10 mms.
Impresión diagnóstica: Examen sin hallazgos sugerentes de disección aórtica. Ateromatosis cálcica de la aorta torácica, abdominal, arterias iliacas y principales ramas de aorta abdominal, sin estenosis significativa. Cicatrices y quistes renales bilaterales. Cardiomegalia moderada. Diverticulos del colon sigmoides sin signos de complicacion. Aumento de volumen prostatico.